TC DE TÓRAX
HALLAZGOS: Árbol traqueobronquial principal permeable. No han aparecido nuevos nódulos pulmonares sospechosos. Se mantiene sin cambios nódulos descritos en exámenes previos (a destacar imagen 130 y 117). No se identifican focos de condensación. Trazas de enfisema pulmonar centrolobulillar, sin cambios. No se observa derrame pleural ni pericárdico. Linfonodos hiliares izquierdos sin cambios (6mm). Corazón de tamaño normal. Grandes vasos mediastínicos de calibre y trayecto conservado. Ateromatosis aortocoronaria. Persisten las lesiones óseas en los cuerpos vertebrales, esternón, costal y diáfisis humeral izquierda, sin cambios. Fractura del séptimo arco costal derecho conocida, consolidada.
IMPRESIÓN DIAGNÓSTICA: Matástasis óseas sin cambios significativos.